TOMOGRAFÍA COMPUTADA DE TÓRAX
HALLAZGOS: Árbol traqueo-bronquial principal permeable. No observo imágenes de condensación ni nódulos mayores de 5 mm. Leve enfisema pulmonar paraseptal. Atelectasia segmentaria medial del lóbulo medio. Superficies pleurales y pericardio sin alteraciones. Corazón de tamaño normal. Calcificaciones en arterias coronarias. Grandes vasos mediastínicos de trayecto y calibre normales. El tronco de la arteria pulmonar mide 20 mm. No se observa linfonodos mediastínicos aumentados de tamaño. Esqueleto torácico sin lesiones de carácter agresivo. Cambios degenerativos de la columna dorsal. Pequeña hernia hiatal por deslizamiento. Calcificaciones puntiformes en el seno renal derecho. Imagen hipodensa de 7 mm en el segmento IV, posiblemente quiste. Pequeña hernia de la línea media supraumbilical encontremos, sin signos de complicación. Hallazgos: Atelectasia segmentaria del lóbulo medio. Leve enfisema pulmonar. Ateromatosis coronaria. Pequeña hernia hiatal. Nefrolitiasis derecha no obstructiva.